Tomografía computada de tórax

Hallazgos:
Árbol tráqueo-bronquial principal permeable. Pulmones sin imágenes de condensación. Mínimo enfisema centrolobulillar. Tenues densidades micronodulares centrolobulillares en los lóbulos superiores, mayor a derecha y lóbulo medio, posiblemente en relación con hábito tabáquico. Nódulos de 7 mm en el segmento superior del lóbulo inferior izquierdo (imagen 135), de 5 mm subpleural en la língula (imagen 182) y de 5 mm en el segmento posterior del lóbulo superior derecho (imagen 103). Otros pequeños nódulos bilaterales menores de 5 mm. No se observa derrame pleural. Grandes vasos mediastínicos de trayecto y calibre normales. No se observa adenopatías mediastínicas. Corazón de tamaño normal. Pericardio sin lesiones. Esqueleto torácico sin lesiones infiltrativas. Secuelas de fracturas de arcos costales anteriores derechos y posteriores izquierdos.

Impresión diagnóstica:
Nódulos pulmonares bilaterales, inespecíficos. Mínimo enfisema pulmonar.